Hallazgos: Tráquea permeable. Ocupación por contenido de partes blandas del árbol bronquial del LID y en menor medida LM y segmento posterior del LSD. Extenso foco de condensación que compromete principalmente los segmentos apical y posterior del LSD asociado a engrosamiento septal liso. Atelectasia parcial del LSD, y completa del LM y del LID. Atelectasia subsegmentaria basal izquierda. Severo hidroneumotórax derecho, con tabiques internos. Tubo de pleurostomía con extremo distal en el aspecto anterior del tercio medio del hemitórax. Engrosamiento y captación de contaste difuso pleural derecho, de hasta 10 mm de espesor. Leve derrame pleural izquierdo, de densidad líquida, sin signos de loculación. Se identifican múltiples nódulos en el espacio extrapleural adyacente a los arcos costales posteriores, compatibles con adenopatías, de hasta 15 mm. Grandes vasos mediastínicos de calibre conservado. El tronco de la arteria pulmonar mide 28 mm de diámetro. Colapso del pulmón derecho determina disminución de calibre de vena pulmonar superior y arteria interlobar derechas. Falta de representación de ramas arteriales para el lóbulo medio en este estudio no dirigido. Cardiomegalia global, con derrame pericárdico laminar, con bolsillo anterior de hasta 7 mm. Múltiples adenopatías en cadena mamaria interna derecha de hasta 13 mm, epipericárdicas de hasta 12 mm, paratraqueal inferior derecha de 12 mm. No se identifican lesiones óseas de aspecto agresivo. Leve enfisema de las partes blandas de la pared torácica derecha.
Impresión: Severo hidroneumotórax derecho organizado, asociado a engrosamiento pleural y múltiples adenopatías intercostales, epipericárdicas y en cadena mamaria interna derechas. Estos hallazgos pueden tener origen neoplásico y, menos probable, inflamatorio crónico. Leve derrame pleural izquierdo. Neumonía del lóbulo superior derecho. Atelectasia completa del lóbulo medio e inferior derecho, con ocupación endoluminal del árbol bronquial de éste último. Falta de representación de ramas arteriales para el lóbulo medio, que puede deberse a la severa atelectasia o a un tromboembolismo pulmonar. Cardiomegalia global, con leve derrame pericárdico.